Tomografía computada de tórax

Hallazgos:
Árbol traqueobronquial principal permeable. Atelectasia subsegmentaria del segmento basal posterior del lóbulo inferior derecho. Banda atelectásica en lóbulo medio. Opacidades en el esmerilado peribronquiales basales izquierdas. Mínimo derrame pleural bilateral. Corazón de tamaño normal. Derrame pericárdico laminar. Grandes vasos mediastínicos de trayecto y calibre normales. Adenopatía peribronquial derecha y preaórtica de 21 y 23 mm respectivamente. Linfonodos mediastínicos prominentes. No se aprecia lesiones óseas traumáticas ni destructivas.

Impresión:
Opacidad en vidrio esmerilado y adenopatías que puede estar en contexto inflamatorio - infeccioso. Atelectasias subsegmentarias. Mínimo derrame pleural bilateral y pericárdico.